Tomografía computada de tórax
Descripción de hallazgos: Examen con opacificación de la arteria pulmonar a nivel del tronco pulmonar con un valor de 185 HU, con adecuada opacificación de sus ramas. En estas condiciones se identifica disminución de las imágenes de trombos en la circulación pulmonar. Persiste defecto de llene para el segmento apical, anterior y posterior del lóbulo superior derecho, de menor tamaño, y para los segmentos superior y basales posteriores del lóbulo inferior derecho. A izquierda los trombos no son evidentes. Tronco de la arteria pulmonar aumentado de calibre, mide aproximadamente 36 mm de diámetro. Corazón aumentado de tamaño a expensas de las cámaras cardíacas derecha, con relación VD/VI > 1 No se observa linfonodos mediastínicos aumentados de tamaño Persiste leve derrame pericárdico No se observa derrame pleural. Árbol traqueo-bronquial principal permeable. Tubo endotraqueal bien posicionado. Sonda enteral avanzada a estómago Han aumentado la extensión de los focos de condensación pulmonares heterogéneos, con áreas hipodensa, de base pleural y morfología en cuña, que comprometen actualmente los segmentos basales posteriores, prácticamente la totalidad segmento superior del lóbulo inferior derecho, los segmentos mediales y laterales del lóbulo medio, y el segmento apical del lóbulo superior derecho. Opacidades en vidrio esmerilado asociados en el lóbulo medio y del segmento apical del lóbulo superior derecho, periféricos. En el hemitórax izquierdo se observa atelectasia pulmonar completa con visualización parcial de los bronquios segmentarios. Esqueleto torácico sin lesiones traumáticas ni infiltrativas
Impresión: Tromboembolismo pulmonar con disminución de las imágenes de trombos al comparar con estudio previo. Persisten signos de sobrecarga a derecha. Signos de hipertensión pulmonar. Atelectasia completa pulmonar izquierda. Extensos focos de condensación y vidrio esmerilado a derecha que corresponde a infarto - hemorragia. Leve derrame pericárdico.